Informe de TC de tórax
Hallazgos: Vía aérea principal permeable. Tubo traqueal con extremo distal en su tercio superior inmediatamente bajo el cricoides, el cuff se encuentra sobre los pliegues vocales. Pulmones poco adecuadamente insuflados, la atelectasia prácticamente completa de ambos lóbulos inferiores. Opacidades parenquimatosas en vidrio esmerilado de distribución difusa que pueden ser de origen infeccioso Leve derrame pleural bilateral. Corazón de tamaño aumentado. No se identifica derrame pericárdico. Grandes vasos mediastínicos de trayecto normales. Aumento del diámetro de la arteria pulmonar, mide 42 mm No se observan linfonodos mediastínicos aumentados de tamaño. No se identifica lesiones óseas traumáticas ni destructivas. CVC yugular derecho con extremo en VCS
Impresión: Opacidades parenquimatosas con densidad en vidrio esmerilado de probable origen infeccioso Atelectasia de ambos lóbulos inferiores Leve derrame pleural bilateral Aumento de tamaño de cavidades cardiacas